Descripción de hallazgos: Tráquea y bronquios permeables, de calibre conservado. Enfisema pulmonar de predominio paraseptal de los lóbulos superiores, sin cambios al comparar con estudio anterior. No se observan focos de condensación ni nódulos sospechosos. Opacidades lineales de aspecto atelectásico subsegmentario en el lóbulo medio y lingular, sin cambios. No se observa derrame pleural. Grandes vasos mediastínicos de trayecto y calibre conservado. Corazón de tamaño normal. Pericardio sin alteraciones. Linfonodos hiliares y mediastínicos normales.
Impresión diagnóstica: Enfisema pulmonar sin cambios significativos al comparar con estudio previo.